Tomografía computada de tórax

Hallazgos:
Arbol tráqueo bronquial principal permeable. Signos de lobectomía total superior derecha y parcial del lóbulo medio. Persiste la atelectasia del lóbulo medio y lóbulos inferiores de similar tamaño que examen previo. Nódulos sólidos pulmonares bilaterales de distribución al azar, impresionan no haber aumentado en número, el mayor en el lóbulo inferior derecho actualmente mide 11 mm y medía 9 mm (imagen 76). Un nódulo de la superficie pleural del segmento basal posterior del lóbulo inferior izquierdo ha aumentado de 13 a 19 mm (imagen 89 fase portal). Una opacidad nodular peribroncovascular en la língula ha aumentado de 6 a 10 mm su diámetro menor (imagen 67, ventana mediastínica) No se observa derrame pleural ni pericárdico. Irregularidad de la superficie pleural izquierda, con finas imágenes densas, de aspecto residual, sin cambios. Corazón de tamaño normal. Grandes vasos mediastínicos normales. No se observan linfonodos mediastínicos aumentados de tamaño . Catéter subclavio izquierdo con su extremo distal en vena innominada. No se observan lesiones óseas traumáticas ni destructivas.

Impresión diagnóstica:
Aumento de tamaño de un nódulo pulmonar del lóbulo inferior derecho, de nódulo peribroncovascular lingular y de nódulo pleural basal izquierdo. Resto del examen sin variaciones significativas.